Descripción de hallazgos: Examen limitado por artefacto de movimiento Vía aérea permeable. Pulmones poco insuflados, no se identifican focos de condensación. Algunas opacidades basales en vidrio esmerilado que podrían estar dadas por el movimiento y el decúbito. Engrosamiento pleural nodular con densidad partes blandas de 10 mm. adyacente al segmento anterior del lóbulo medio (imagen 112). Otros pequeño nódulos en segmento apical del LSD (imagen 72), otra de 4 mm en lóbulo medio (imagen 153) Mínimo derrame pleural izquierdo. Corazón de tamaño normal con leve abombamiento apical. No se identifica derrame pericárdico. Grandes vasos mediastínicos de calibre normal con ateromatosis parcialmente calcificada de la aorta y vasos supraaórticos. No se identifican adenopatías mediastínicas. Esqueleto óseo torácico sin lesiones de aspecto agresivo. Cambio degenerativos de la columna torácica y glenohumerales bilaterales. Osificación del ligamento longitudinal anterior.
Impresión: Leve derrame pleural izquierdo. Nódulo sólido pleural y pulmonares derechos de aspecto indeterminados. Ateromatosis parcialmente calcificada de la aorta y vasos supraaórticos. Hallazgos sugerentes de Hiperostosis esquelética difusa (DISH)